Tomografía computada de tórax

Hallazgos:
Conglomerado de adenopatías paratraqueal superior e inferior derecho, con extensión al lóbulo superior derecho y áreas hipodensas centrales, en conjunto alcanza un tamaño de 55 x 38 x 53 mm, comprime la pared lateral derecha de la tráquea, el esófago y el cayado de la vena ácigos, sin determinarse un plano de clivaje con la pared de la vía aérea ni el esófago. Se acompaña de otras adenopatías de centro hipodenso paratraqueales inferiores derechas de hasta 21 mm. Vía aérea principal permeable. No se observa focos de condensación. Nódulos con morfología alargada siguiendo las divisiones bronquiales en el segmento apicoposterior de lóbulo superior izquierdo, con densas calcificaciones y leve retracción de la pleura adyacente, de aspecto secuelar. Otro nódulo más pequeño de similares características en el segmento basal posterior del lóbulo inferior izquierdo. Pequeños nódulos calcificados derechos, también benignos. No se observa nódulos pulmonares de carácter sospechoso ni derrame pleural. Grandes vasos mediastínicos permeables. Placas de ateroma no calcificadas en arco aórtico y aorta descendente, de superficie ulcerada, con una dilatación sacular a nivel de la aorta ascendente proximal, a la altura de la arteria pulmonar izquierda, de 33 mm. Placas de ateroma no calcificadas en el origen de los troncos supraaórticos, no significativas. Corazón de tamaño normal, calcificaciones coronarias. No se observa derrame pericárdico. Tiroides aumentada de tamaño. Calcificaciones puntiformes mamarias bilaterales. Sin lesiones óseas de carácter agresivo.

Impresión diagnóstica:
Masa adenopática mediastínica derecha de aspecto neoplásico, según lo descrito. Adenopatías mediastínicas derechas. Ateromatosis aortocoronaria, con placas de aspecto vulnerable en aorta descendente y pequeño aneurisma de aorta descendente proximal. Bocio leve.